TC de tórax

Descripción de hallazgos:
En este estudio de control ya no se identifican las imágenes de trombos para las ramas segmentarias de la arteria pulmonar para el lóbulo superior izquierdo, con extensión a ramas subsegmentarias. Tampoco han aparecido nuevos defectos de llene que sugieran tromboembolismo. Vía aérea principal permeable. Menor expansión pulmonar. Aumento del derrame pleural bilateral, mayor a izquierda, siendo ambos de moderada cantidad, con componente intracisural a derecha, no identificando signos de loculación. Leve disminución de tamaño del foco de condensación cavitado y de las opacidades en vidrio esmerilado del lóbulo superior derecho. Persisten algunos pequeños focos de relleno alveolar en lóbulo inferior derecho, parcialmente comparables con estudio previo debido a la menor insuflación por el aumento del derrame pleural. Mayor engrosamiento liso de los septos, particularmente en lóbulos superiores, que pudiera ser de origen congestivo. Dilatación auricular izquierda. No se aprecia derrame pericárdico significativo. El tronco arterial pulmonar mide 29 mm. Vía venosa central derecha con extremo distal en aurícula derecha. Vía venosa epicutánea izquierda con extremo distal en innominada. Resto del estudio sin nuevos hallazgos.

Impresión:
Repermeabilización de las imágenes de trombos en relación al lóbulo superior izquierdo. Moderado derrame pleural bilateral, que ha aumentado respecto a estudio previo. Leve disminución de las opacidades pulmonares bilaterales según lo descrito. Han aparecido signos sugerentes de congestión pulmonar.